TC de tórax

Hallazgos:
Tráquea y bronquios fuentes permeables. Numerosos focos de condensación comprometiendo todos los lóbulos pulmonares, de distribución periférica y central, con broncograma aéreo. Se observan linfonodos aumentados de tamaño para aórticos, para traqueal inferior derecho y subcarinal. Grandes mediastínicos de calibre y trayecto conservado. Cámaras cardiacas de tamaño normal. No se observa derrame pleural. No se observa nodulos o masas en las glandulas SSRR.

Impresión:
Condensaciones multifocales . Por el cuadro clínico asociado, se plantea como principal diagnóstico diferencial lesión neoplásica multifocal . Por la distribución de las condensaciones, parece menos probable un COP o una neumonía eosinófila.